INFORME DE TC DE TÓRAX
Antecedentes clínicos Ca de próstata. Etapificación. Hallazgos. Vía aérea principal permeable. Secreciones en el bronquio fuente izquierdo. Algunas bronquiectasias cilíndricas bilaterales. No se identifica lesiones nodulares pulmonares sospechosas ni áreas de condensación. Trazas de enfisema centrolobulillar. Bandas parenquimatosas cicatriciales en los lóbulos superiores y lóbulo medio. No hay evidencias de derrame pleural. Corazón de tamaño normal. Placas de ateroma calcificadas en arterias coronarias. Aorta de calibre normal, con placas de ateroma parcialmente calcificadas en las paredes y en troncos supraaórticos algunas parcialmente calcificadas, mayor en el origen de arteria subclavia izquierda. Arteria pulmonar de calibre normal. No se identifica adenopatías mediastínicas. No hay evidencias de lesiones óseas destructivas. Secuelas de fracturas costales anteriores bilaterales. Pequeña hernia hiatal por deslizamiento.
IMPRESIÓN: Examen sin evidencias de diseminación al tórax. Bronquiectasias bilaterales. Mínimo enfisema pulmonar. Ateromatosis aortocoronaria y de troncos supraaórticos.